DESCRIPCIÓN DE HALLAZGOS: Tráquea y bronquios principales permeables. Estructuras vasculares mediastínicas de trayecto y calibre normal. Ateromatosis cálcica aórtica y coronaria. Los dos pequeños nódulos pulmonares en control de LM y LSI no presentan cambios (imagen 92 y 72 respectivamente) . No han aparecido nuevas lesiones pulmonares. Silueta cardíaca de tamaño normal. No se observa linfonodos mediastínicos aumentados de tamaño. No se observa derrame pleural.
IMPRESIÓN: Pequeños nódulos pulmonares estables en tamaño.